TC DE TÓRAX

HALLAZGOS:
Árbol traqueobronquial principal permeable. Persiste foco de condensación en el segmento medial del lóbulo medio, el que se observa de similar extensión que en estudio previo, con presencia de broncograma aéreo y menor retracción de la pleura adyacente. Se observa además una disminución de las opacidades centrolobulillares en vidrio esmerilado y de los engrosamientos septales descritos en examen previo. Persiste nódulo mal definido en el segmento posterior del lóbulo inferior izquierdo, de similares características. No han aparecido nuevos focos de condensación ni nódulos. No se observa derrame pleural ni neumotórax. Grandes vasos mediastínicos de calibre y trayecto normales. Corazón de tamaño normal. Leve cantidad de líquido pericárdico laminar. No se observa linfonodos mediastínicos aumentados de tamaño. Esqueleto torácico sin lesiones.

IMPRESIÓN:
Focos de condensación descritos, de similar extensión que en examen previo. Disminución de las opacidades centrolobulillares y engrosamiento septal. Derrame pericárdico laminar.